TC de tórax

Hallazgos:
Tráquea y bronquios principales permeables. Pulmones adecuadamente insuflados. Sin imágenes de condensación. Nódulos pulmonares de forma irregular en lóbulo superior derecho (imagen 103), lóbulo superior izquierdo (imagen 102) y lóbulo inferior derecho (imagen 259), todos menores de 6 mm. Otros pequeños nódulos calcificados menores a 5 mm distribuidos bilateralmente. Pleura y pericardio sin alteraciones. Corazón de tamaño normal. Grandes vasos mediastínicos de calibre y trayecto normales. Leve calcificación aórtica y coronaria. Linfonodos mediastínicos e hiliares menores a 10 mm. Sin lesiones óseas destructivas.

Impresión:
Pequeños nódulos pulmonares bilaterales de naturaleza indeterminada, se sugiere controlar con tomografía computada de baja dosis en seis meses.